TC DE TÓRAX
DESCRIPCIÓN DE HALLAZGOS: Traquea y bronquios principales permeables. Campos pulmonares bien expandidos . Nódulo en vidrio esmerilado de bordes mal definidos que mide 8 mm ubicado en el segmento posterior del lóbulo superior derecho. No hay condensaciones. No hay signos de enfermedad de vía aérea pequeña. se observa derrame pleural bilateral de leve cuantía . No hay signos de tromboembolismo pulmonar. Aumento de calibre de arteria pulmonar en su tronco mide 3,9 cm . Corazón de tamaño normal. No hay derrame pericardio .
IMPRESIÓN: Nódulo pulmonar derecho indeterminado. Aumento de calibre del tronco de la arteria pulmonar. No hay signos de tromboembolismo pulmonar.